Descripción de hallazgos:
Pulmones marcadamente hipoinsuflados. Marcado ascenso diafragmático derecho. Tubo traqueal en posición baja, a nivel de la carina. Opacidad focal en vidrio esmerilado peribroncovascular de 18 mm en el segmento anterior del lóbulo superior izquierdo. Atelectasia completa de los lóbulos inferiores. Derrame pleural bilateral moderado. Trombosis de las venas yugulares, braquiocefálicas y de la porción más craneal de la vena cava superior, con abundante desarrollo de colaterales en la pared torácica a derecha. Restantes grandes vasos del mediastino permeables y de calibre conservado. Calcificaciones parietales aórticas. Corazón aumentado de tamaño. Ventrículo izquierdo adelgazado en la región apical, de aspecto secuelar isquémico Calcificaciones en el anillo mitral y el plano valvular aórtico, así como en las arterias coronarias. No se observa derrame pericárdico. Signos de cirugía de revascularización miocárdica. No se identifica adenopatías mediastínicas. Sonda enteral avanzada a estómago. Marcados signos de edema de partes blandas de la pared torácica, especialmente en la región pectoral derecha. Aumento difuso de la densidad ósea, posiblemente en contexto de nefropatía crónica. Alambres de esternotomía continuos, con una separación de aproximadamente 8 mm entre los segmentos óseos esternales. Electrodos epicárdicos. Glándula tiroides aumentada de tamaño.

Impresión:
Atelectasia de lóbulos inferiores. Moderado derrame pleural bilateral. Signos de trombosis venosa crónica yugular y braquiocefálica bilateral y de vena cava superior. Tubo traqueal en posición baja. Ateromatosis aortocoronaria. Cardiomegalia. Opacidad focal en vidrio esmerilado en el lóbulo superior izquierdo, inespecífica.